Informe de TC de tórax
Hallazgos: Aorta torácica de calibre y trayecto conservados en todos sus segmentos. Pequeñas placas de ateroma calcificadas a nivel del cayado aórtico. No se observan signos de hematomas intramurales, disección ni ulceras perforantes. Como variante anatómica se observa origen desde un tronco común de la arteria carótida común y el tronco braquicefálico derechos. Tronco de la arteria pulmonar de 33 mm de diámetro. No se identifican defectos de llene sugerentes de trombos en el árbol bronquial principal, ni tampoco de sus ramas segmentarias. Corazón de tamaño normal. Pericardio sin alteraciones. Linfonodos mediastínicos de tamaño normal. Superficies pleurales y pericardio sin alteraciones. Árbol traqueo-bronquial principal permeable. Pulmones adecuadamente insuflados, sin imágenes de condensación. Pequeño nódulo pulmonar en el lóbulo medio de 4 mm, sin cambios. Esqueleto torácico sin lesiones. Como hallazgo incidental se observan quistes simples hepáticos y renales bilaterales de hasta 25 y 9 mm respectivamente.
Impresión: Examen negativo para síndrome aórtico agudo y tromboembolismo pulmonar. Pequeño nódulo pulmonar derecho benigno (más de 2 años de evolución sin cambios).. Quistes simples renales y hepáticos.